TC de tórax
Hallazgos: Árbol traqueo-bronquial principal permeable. Pulmones sin imágenes de condensación. Persiste nódulo sólido de 5 mm en el segmento superior del lóbulo inferior izquierdo (imagen 147). No se observa nuevos nódulos pulmonares. Bandas atelectásicas bibasales y opacidad triangular basal posterior derecha, también de aspecto atelectásico. Imágenes aisladas de enfisema pulmonar. Superficies pleurales y pericardio sin alteraciones. Corazón de tamaño normal. Grandes vasos mediastínicos de trayecto y calibre normales. Ateromatosis cálcica aórtica. No se observa linfonodos mediastínicos aumentados de tamaño. Esqueleto torácico sin lesiones traumáticas ni infiltrativas evidentes. Espondilosis dorsal multisegmentaria. Tiroides aumentada de tamaño, se observa tres nódulos hipodensos izquierdos de hasta 15 mm.
Impresión diagnóstica: Nódulo pulmonar izquierdo, sin cambios respecto a estudio previo. Ateromatosis aórtica. Nódulos tiroideos izquierdos.